Tomografía computada de tórax
Hallazgos: Árbol traqueo-bronquial principal permeable. Pulmones sin imágenes sugerentes de condensación. En el segmento superior del lóbulo inferior derecho se observa una opacidad nodular en vidrio esmerilado de aproximadamente 10 mm, con un pequeño componente sólido de aproximadamente 3 mm, no presente en estudios previos. Pequeño nódulo subpleural basal posterior izquierdo de 3 mm, estable desde 2012. Superficies pleurales y pericardio sin alteraciones. Corazón de tamaño normal. Grandes vasos mediastínicos de trayecto y calibre normales. No se observa linfonodos mediastínicos mayores de 10mm. Esqueleto torácico sin lesiones.
Impresión diagnóstica: Opacidad nodular en vidrio esmerilado en el lóbulo inferior derecho, de naturaleza indeterminada. Se sugiere controlar en 3 - 6 meses.